INFORME DE TC DE TÓRAX

DESCRIPCIÓN DE HALLAZGOS:
Examen técnicamente adecuado, con buena opacificación de la arteria pulmonar y sus ramas. No se observan defectos de llene en el árbol arterial pulmonar compatibles con trombos. Tronco de la arteria pulmonar de 32mm de diámetro. Dilatación de las ramas principales de la arteria pulmonar y disminución del calibre hacia distal en ramas segmentarias y subsegmentarias, compatibles con signos de hipertensión pulmonar. Leve cardiomegalia, con crecimiento ventricular izquierdo y con relación VD/VI < 1. Aorta elongada con múltiples placas ateromatosas, algunas calcificadas. No se observan linfonodos mediastínicos aumentados de tamaño. Leve derrame pleural derecho asociado a atelectasia pasiva de segmentos basales. No se observa derrame pericárdico. Árbol traqueo-bronquial principal permeable. Pulmones adecuadamente insuflados. Foco de condensación en el segmento basal posterior del LII. Pequeños nódulos subpleurales izquierdos, inespecíficos, que podrían corresponder a linfonodos. Hernia hiatal.

IMPRESIÓN:
Examen sin evidencias de tromboembolismo pulmonar. Signos de hipertensión pulmonar. Leve derrame pleural derecho asociado a atelectasia pasiva de segmentos basales. Foco de condensación basal izquierdo. Leve cardiomegalia. Hernia hiatal.